Informe de TC de tórax

Descripción de hallazgos:
Tronco de la arteria pulmonar mide 27 mm, es permeable al igual que sus ramas intrapulmonares, no hay evidencia de tromboembolismo. Corazón aumentado de tamaño, con dilatación global de sus cavidades. Calcificaciones aórticas y coronarias. Placa de ateroma de superficie irregular en el arco aórtico. Traquea y bronquios principales permeables. Extensas bronquiectasias cilíndricas y quísticas distribuidas en ambos campos, comprometiendo tanto lóbulos superiores como inferiores, con importantes fenómenos de atrapamiento aérea secundarios, algunas de estas presentan paredes engrosadas, reflejando cambios inflamatorios. En el campo pulmonar derecho se observa dos nódulos espiculados, de 10 mm cada uno, en lóbulo superior e inferior (imágenes 85 y 130). No hay adenopatías mediastínicas. Derrame pleural bilateral, de leve cuantía. Sonda enteral por esófago torácico, con extremo distal dirigido al abdomen. Incidentalmente se observan nódulos tiroideos. Fracturas flexo - compresivas de cuerpos vertebrales dorsales medios y bajo, escleróticas, de aspecto no reciente.

Impresión:
Examen negativo para tromboembolismo pulmonar. Extensas bronquiectasias bilaterales. Nódulos espiculados en campo pulmonar derecho, se sugiere controlar. Leve a moderado derrame pleural bilateral. Cardiomegalia. Ateromatosis aórtica y coronaria. Nódulos tiroideos.